INFORME DE TC DE TÓRAX
HALLAZGOS: Vía aérea principal permeable. Leve engrosamiento de la pared tráqueo-bronquial bilateral en forma difusa. No se observan focos de condensación. Bronquiectasias en el lóbulo superior izquierdo, asociadas aérea de retracción pulmonar y disminución del volumen del segmento ápico posterior, de aspecto cicatricial. Engrosamiento pleural bilateral residual de predominio apical. Patrón reticular, con áreas de fibrosis y enfisema de localización bibasal y periférica, más marcado a izquierda. Mínimo enfisema paraseptal bilateral en lóbulos superiores. Pequeño nódulo pulmonar en segmento apical del lóbulo superior derecho, menor de 4 mm. No se observa derrame pleural ni pericárdico. Cámaras cardíacas de tamaño normal. Grandes vasos mediastínicos de calibre normal. No se identifican linfonodos mediastínicos aumentados de tamaño. Hernia diafragmática posterior izquierda de contenido adiposo. Esqueleto óseo sin alteraciones relevantes.
IMPRESIÓN: Sin hallazgos sospechosos de compromiso inflamatorio vascular pulmonar o de la vía aérea. Atelectasia cicatricial parcial en el LSI y bronquiectasias, compatible con secuelas de TBC. Enfisema paraseptal apical bilateral. Enfisema asociado a cambios cambios fibrosos en las bases.